Informe de TC de tórax
Hallazgos: Reservorio quimioterapia en región pectoral derecha con extremo distal en vena cava superior. Árbol traqueo-bronquial principal permeable. Esófago-yeyuno anastomosis permeable, con sonda enteral en su interior. Se observa leve extravasación del medio de contraste oral, sin colección adyacente. No se observan nódulos sospechosos. Derrame pleural bilateral moderado, asociado a atelectasias pasivas bibasales y bandas atelectasicas subsegmentarias. Leve derrame pericárdico. Corazón de tamaño normal Grandes vasos mediastínicos de trayecto y calibres normales Nódulo tiroideo derecho No se observan linfonodos mediastínicos aumentados de tamaño. Esqueleto torácico con cambios degenerativos leves. Lesión esclerótica en 7° arco costal posterior.
Impresión diagnóstica: Filtración de esófago-yeyuno anastomosis. Atelectasias bibasales Derrame pleural bilateral moderado